TC DE TÓRAX

HALLAZGOS:
Tráquea y bronquios principales permeables. Estructuras vasculares mediastínicas de trayecto y calibre normales. No se observa linfonodos mediastínicos aumentados de tamaño. Corazón de tamaño normal. Pericardio fino. Nódulo sólido de 4,5 mm diámetro en el lóbulo inferior izquierdo (imagen 198). Nódulo sólido de 5 mm de diámetro en el centro del lóbulo medio (imagen 134).

IMPRESIÓN:
Pequeños nódulos pulmonares de naturaleza indeterminada. Si no existen factores de riesgo, el plazo de control sugerido es en 12 meses.